Hallazgos: Árbol traqueo-bronquial principal permeable. Parénquima pulmonar sin imágenes de condensación. Pequeño nódulo en el segmento anterior del LSI, de similar tamaño y leve menor densidad respecto al examen previo, de 4 mm. (imagen 72) Corazón de tamaño normal. No se observa derrame pericárdico. Grandes vasos mediastínicos de trayecto y calibre normales No se observa linfonodos mediastínicos aumentados de tamaño. No se observa derrame pleural. Esqueleto torácico sin lesiones destructivas. Reservorio de quimioterapia en el espesor del tejido subcutáneo sobre el pectoral izquierdo, con extremo distal de catéter a nivel de VCS.
Impresión diagnóstica: Pequeño nódulo pulmonar izquierdo sin cambios significativos respecto a examen previo.